INFORME DE TC DE TÓRAX

DESCRIPCIÓN DE HALLAZGOS:
Árbol tráqueo-bronquial principal permeable. Grandes vasos mediastínicos de trayecto y calibre normal. No se observan defectos de llene en el árbol arterial pulmonary. Tronco de la arteria pulmonar de 26 mm de diámetro. Aumento de tamaño de cámaras cardiacas, la auricula izquierda mide hasta 7 cm. Discretas placas de ateroma calcificadas en el arco aórtico. Pulmones bien insuflados, sin focos de condensación ni nódulos mayores a 3 mm. Pequeño nódulo calcificado adosado a la pleura en el LSI. Fenómenos hipoventilatorios bibasales. No se observa derrame pleural. No se observa linfonodos mediastínicos aumentados de tamaño. En ventana ósea no se observan lesiones óseas traumáticas ni destructivas en los segmentos visibles.

IMPRESIÓN DIAGNÓSTICA:
Examen sin evidencia de lesiones traumáticas intratorácicas. Cardiomegalia.